Antecedentes clínicos: EPOC descompensada.
Hallazgos: Tráquea y bronquios principales permeables. Pulmones poco insuflados, Escasas opacidades reticulares subpleurales en ambos lóbulos inferiores, de predominio basal y posterior que disminuyen pero no desaparecen en decúbito. No se identifican elementos categóricos de fibrosis pulmonar. No se observan nódulos pulmonares sospechosos. Grandes vasos mediastínicos de calibre normal. Tronco de la arteria pulmonar de 25 mm. Mínima cantidad líquido pericárdico. No se observa derrame pleural. Corazón de tamaño límite alto. No se observan linfonodos mediastínicos ni axilares aumentados de tamaño. Esqueleto torácico sin lesiones destructivas ni infiltrativas evidentes.
Impresión diagnóstica: Escaso retículo subpleural bibasal inespecífico, puede corresponder a hipoventilación, pero no es posible descartar enfermedad pulmonar intersticial inicial, se sugiere controlar. Discreta cardiomegalia.